Descripción de hallazgos: Árbol traqueo-bronquial principal permeable. Extensos focos de condensación multifocales, predominantemente periféricos y mayor en ambos lóbulos inferiores, con múltiples opacidades en vidrio esmerilado de similar distribución que compromete a todo los lóbulos pulmonares, algunas con engrosamiento septal con apariencia de empedrado. No se observa derrame pleural. Corazón de tamaño normal. Superficie pericárdica sin alteraciones. Placas de ateroma calcificado en arterias coronarias. Grandes vasos mediastínicos de calibre normales. Múltiples placas de ateroma calcificadas en el arco aórtico y aorta descendente. No se observan linfonodos mediastínicos ni axilares aumentados de tamaño. En el esqueleto torácico no se observan lesiones óseas destructivas. Cambios degenerativos dorsales. Densidad hepática disminuida en forma difusa. Pequeño nódulo tiroideo derecho de 7 mm.
Impresión: Neumonía multifocal, con hallazgos altamente sospechosos de neumonía por COVID-19. Ateromatosis aórtica y coronaria. Esteatosis hepática. Nódulo tiroideo derecho.